Descripción de hallazgos:
Artefacto de movimiento respiratorio y cardíaco. Vía aérea principal permeable. No se observa focos de condensación. Nódulo pulmonar de 4 mm en el segmento basal anteromedial del lóbulo inferior izquierdo. Derrame pleural laminar izquierdo. Grandes vasos mediastínicos permeables y de calibre conservado, con calcificaciones parietales aórticas y en troncos supraaórticos. Corazón de tamaño conservado. No se observan trombos intracavitarios. Aumento de volumen y densidad de partes blandas adyacentes de la articulación esternoclavicular izquierda, que presenta leve a moderada cantidad de líquido intraarticular. Linfonodos cervicales inferiores y prevasculares izquierdos aumentados de tamaño hasta 12 mm. No se observa otras lesiones óseas traumáticas o infiltrativas.

Impresión:
Signos de artritis esternoclavicular izquierda. Derrame pleural laminar izquierdo. Pequeño nódulo pulmonar izquierdo de naturaleza indeterminada. Ateromatosis aórtica y de troncos supraaórticos.